TC de tórax
Descripción de hallazgos: Vía aérea principal permeable. No se observa focos de condensación. Atelectasias subsegmentarias bibasales. Pequeños focos periféricos de vidrio esmerilado en los lóbulos superiores, el mayor en el segmento anterior del lóbulo superior izquierdo, inespecíficos. Engrosamiento septal liso leve. Derrame pleural bilateral leve. No se observa neumotórax. Aumento de calibre del tronco arterial pulmonar hasta 34 mm. Restantes vasos del mediastino permeables y de calibre conservado. Corazón de tamaño normal. Mínimo derrame pericárdico. Linfonodos mediastínicos de tamaño normal. Tiroides aumentada de tamaño, especialmente el lóbulo izquierdo, con nódulos y calcificaciones bilaterales. Catéter yugular derecho con extremo distal insinuado vena cava superior. Secuelas de fracturas costales anteriores izquierdas. Leve disminución de altura cuerpos vertebrales dorsales inferiores lumbares. Material hiperdenso en cuerpos vertebrales lumbares superiores.
Impresión: Signos de hipertensión pulmonar. Leve derrame pleural bilateral. Signos de edema pulmonar. Bocio nodular.